TOMOGRAFÍA COMPUTADA DE TÓRAX
ANTECEDENTES CLÍNICOS: Dolor torácico crónico.
HALLAZGOS: Vía aérea principal permeable. No se observa focos de condensación ni nódulos pulmonares sospechosos. Superficie pleural lisa, sin derrame. Grandes vasos mediastínicos permeables y de calibre normal. Corazón de tamaño normal, sin derrame pericárdico. No se identifica adenopatías mediastínicas, hiliares o axilares. Esqueleto torácico sin lesiones traumáticas o infiltrativas.
IMPRESIÓN: Sin hallazgos patológicos.